Informe de TC de tórax

Descripción de hallazgos:
Examen técnicamente adecuado, con buena opacificación de la arteria pulmonar y sus ramas. No se observan defectos de llene en el árbol arterial pulmonar compatibles con trombos. Tronco de la arteria pulmonar de 27 mm de diámetro. Cámaras cardiacas de tamaño conservado, con relación VD/VI < 1. Ateromatosis de arterias coronarias. Grandes vasos mediastínicos sin alteraciones. Placa parcialmente calcificada, de aspecto vulnerable, a nivel del arco aortico. No se observan linfonodos mediastínicos aumentados de tamaño. Pericardio sin alteraciones. Árbol traqueo-bronquial principal permeable. Tubo traqueal monobronquial derecho. Pequeños nódulos centrolobulillares en segmento posterior del LSD de aspecto inflamatorio- infeccioso. Leve derrame pleural bilateral con atelectasias bibasales. Esqueleto torácico sin lesiones traumáticas ni infiltrativas evidentes.

Impresión diagnóstica:
Examen sin evidencias de tromboembolismo pulmonar. Tubo traqueal monobronquial derecho. Pequeños nódulos centrolobulillares en lobulo superior derecho de aspecto inflamatorio -infeccioso. Leve derrame pleural bilateral con atelectasias bibasales. Ateromatosis aortocoronaria.